TC de tórax

Descripción de hallazgos:
Árbol traqueobronquial principal permeable. Pulmones adecuadamente insuflados. En pulmón derecho se identifican dos nódulos sólidos de la cisura menor, adyacentes entre sí, de 5 y 8 mm, inespecíficos. Quiste pulmonar del lado del lóbulo inferior izquierdo. Superficies pleurales y pericardio sin alteraciones. Corazón de tamaño normal. Grandes vasos mediastínicos de trayecto y calibre conservados. No se observan linfonodos mediastínicos aumentados de tamaño. Esqueleto torácico sin evidencia de neoplasias, lesiones traumáticas o destructivas. Cambios degenerativos de la columna dorsal.

Impresión diagnóstica:
Examen sin hallazgos significativos.